Descripción de hallazgos:
Árbol tráqueo-bronquial principal permeable. Grandes vasos mediastínicos de trayecto y calibre normal. Pulmones moderadamente insuflados, con múltiples lesiones redondeadas bilaterales, que miden desde 1,5 a 3,8 cm, algunas cavitadas. La masa de mayor tamaño se ubica en la región basal izquierda. Derrame pleural laminar bilateral. Adenopatías mediastínicas, la mayor de ellas subcarinal, mide 2,7 cm, impresiona con centro necrótico. Corazón de tamaño normal. Sonda enteral avanzada hasta el abdomen.

Impresión:
Masa basal derecha asociada a múltiples nódulos bilaterales algunos cavitados, de origen neoplásico. Adenopatías mediastínicas. Derrame pleural laminar bilateral.